Informe de TC de tórax
Hallazgos: Tráquea y bronquios principales permeables. No se observa focos de condensación. Alteración de arquitectura pulmonar en patrón reticular periférico y basal bilateral, asociado a bronquiectasias y bronquiolectasias por tracción y vidrio esmerilado concordante. No se evidencia imágenes de panal. No se observan nódulos mayores de 6 mm. Superficies pleurales libres. Pericardio sin alteraciones. Corazón de tamaño normal. Ateromatosis coronaria y algunas placas banales en la válvula aórtica. El tronco arteria pulmonar mide 35 mm, con una relación arteria pulmonar/aórtica mayor a 1. Ateromas calcificados aórticos y en los vasos supra aórticos. No se observan linfonodos mediastínicos mayores de 10 mm. En el esqueleto torácico no se observan lesiones destructivas. Cambios degenerativos dorsolumbares.
Impresión: Enfermedad pulmonar intersticial difusa, con elementos de fibrosis, en patrón de posible UIP. Signos de hipertensión pulmonar. Ateromatosis aórtica, vasos supraaórticos y coronarias.